Tomografía computada de tórax

Hallazgos:
Tráquea y bronquios principales permeables. No se observa focos de condensación ni nódulos pulmonares sospechosos. Superficies pleurales sin alteraciones, no hay presencia de derrame. Grandes vasos de calibre y trayecto conservado. Corazón de tamaño normal. No se identifica derrame pericárdico. No se observa adenopatías hiliares, mediastínicas ni axilares. Discreto aumento de tamaño de glándula tiroidea, sin cambios.

Impresión:
Examen sin hallazgos sugerentes de diseminación intratorácica de su enfermedad de base.